Informe de TC de tórax

Hallazgos:
Vía aérea central permeable, con engrosamiento bilateral de las paredes bronquiales. Extenso enfisema paraseptal y centrolobulillar bilateral, con numerosas bulas bilaterales, las de mayor tamaño en los lóbulos inferiores, alcanzando casi los 8 cm. No se observa focos de condensación ni nódulos mayores de 3 mm. Material de sutura en los lóbulos inferiores. No se observa derrame pleural. Aorta torácica de calibre conservado, con algunas placas de ateroma parietales calcificadas. El tronco de la arteria pulmonar mide 31 mm. Corazón de tamaño conservado. Calcificaciones en arterias coronarias. Linfonodos retrocrurales derechos de hasta 10 mm. Pequeña hernia hiatal por deslizamiento.

Impresión:
Enfisema pulmonar buloso. Ateromatosis cálcica aórtica y de arterias coronarias. Aumento de calibre del tronco de la arteria pulmonar, hallazgo que pudiera traducir cierto grado de hipertensión pulmonar.